Tomografía computada de tórax
Hallazgos: Árbol traqueo-bronquial principal permeable. Atelectasia parcial de los lóbulos inferiores, del segmento lateral del lóbulo medio y atelectasias en banda en la língula. Opacidades en vidrio esmerilado peribroncovasculares pequeñas en el lóbulo superior derecho. Aumento del derrame pleural bilateral, actualmente de moderada cuantía, a derecha con algunos contornos convexos en el lóbulo superior. No se observa neumotórax. Corazón de tamaño normal, líquido pericárdico laminar. Calcificaciones coronarias y del plano valvular aórtico. Leve dilatación del tronco de arteria pulmonar, mide 31 mm. Ateromatosis cálcica del arco aórtico y aorta descendente. No se observan linfonodos mediastínicos aumentados de tamaño. Catéter central periférico derecho con extremo distal en vena cava superior. Sin lesiones óseas de carácter agresivo. Nódulos renales exofíticos hipodensos, posiblemente quistes.
Impresión diagnóstica: Aumento del derrame pleural bilateral, actualmente de moderada cuantía y con signos de incipiente loculación a derecha. Opacidades en vidrio esmerilado en el lóbulo superior derecho, inespecíficas, puede ser de origen inflamatorio. Dilatación del tronco de la arteria pulmonar. Ateromatosis aortocoronaria.